Informe de TC de tórax

Descripción de hallazgos:
Árbol tráqueo-bronquial principal permeable. Grandes vasos mediastínicos de trayecto normal. Tronco de la arteria pulmonar de calibre aumentado. Mide 34 mm. Calcificaciones parietales aorticas y de arterias subclavias. Corazón de tamaño aumentado, a expensas principalmente de aurícula izquierda (que mide 13 x 8 cm). Prótesis valvular mitral. Imagen ovalada, bien definida, en el segmento basal anteromedial del LII, de 48 x 25 mm, que contacta pleura mediastínica, tiene densidad espontanea de 55 UH y no realza con el contraste. Densidad en vidrio esmerilado y engrosamiento septal del LII, Pequeña área de densidad en vidrio esmerilado en segmento apical del LSD. Áreas de enfisema paraseptal y centrolobulillar en lóbulos superiores. No se observa derrame pleural. No se observa linfonodos mediastínicos aumentados de tamaño. Colapso de platillos vertebrales de cuerpos dorsales bajos compatible con fractura.

Impresión:
Masa ovalada del LII, sus características sugieren un hematoma intrapulmonar. Cardiomegalia gigante. Leve enfisema. Signos de hipertensión pulmonar.